Informe de TC de tórax
Descripción de hallazgos: Tronco de arteria pulmonar de calibre normal, ramas principales e intrapulmonares permeables, sin evidencia de tromboembolismo. Corazón de tamaño global conservado, sin dilatación del VD. Aorta torácica parcialmente opacificada, presenta ateroma parietal, también presente en troncos supraaórticos. Presencia de adenopatías paratraqueal y en hilios pulmonares, posiblemente reactivas. No hay derrame pleural ni pericárdico. Vía aérea central permeable. Parénquima pulmonar parcialmente insuflado, opacidad en vidrio esmerilado asociado a retículo y escasa consolidación, sin distorsión de la arquitectura ni retracción significativas, en distribución preferente basal, periférica, y mayor compromiso de segmentos posteriores de ambos campos. Respecto a tomografía precedente las opacidades han disminuido significativamente en densidad, y no se observan nuevas opacidades. No se aprecian neumotórax ni neumomediastino.
Impresión: Examen negativo para tromboembolismo pulmonar. Neumonía multifocal en evolución, han disminuido significativamente de densidad las opacidades pulmonares. Ateromatosis de la aorta torácica.